INFORME DE TC DE TÓRAX
DESCRIPCIÓN DE HALLAZGOS: Tráquea y bronquios principales permeables. No se identifica alteraciones densitométricas en el parénquima pulmonar. Nodulo de 4 mm en el segmento basal anteromedial del lobulo inferior izquierdo. No se observa derrame pleural. No se identifica linfonodos mediastínicos mayores de 10 mm de diámetro. Aorta y ramas principales de calibre conservado, permeables. Corazón de tamaño conservado. No se observa derrame pericárdico.
IMPRESIÓN: Pequeño nodulo de naturaleza indeterminada en el lobulo inferior izquierdo.